Descripción de hallazgos:
Árbol traqueo-bronquial permeable y de pared engrosada. Foco de condensación en el segmento basal lateral del LID en regresión. No se observan nuevas imágenes de relleno alveolar. Opacidades reticulares y en vidrio esmerilado a nivel ambos segmentos basales posteriores de lóbulos inferiores. Han regresado gran parte de los nódulos visualizados en los lóbulos inferiores en TC de abdomen y pelvis del 25.04.18. Actualmente se observan nódulos sólidos en el segmento superior del LID de 2 mm (imagen 122) y 4 mm (imagen 135), en el segmento basal lateral del LID de 2 mm (imagen 157) y 3 mm en el segmento superior de LII (imagen 120). No se observa derrame pleural. Superficies pleurales y pericardio sin alteraciones. Corazón de tamaño normal. Grandes vasos mediastínicos de trayecto y calibre normal. No se observan linfonodos mediastínicos aumentados de tamaño. No se observan lesiones óseas traumáticas ni destructivas en el esqueleto torácico.

Impresión:
Ha regresado el foco de condensación, derrame pleural y gran parte de los nódulos visualizados en examen previo. Nódulos pequeños en ambos lóbulos inferiores, de carácter inespecífico.